Informe de TC de tórax

Hallazgos:
Artefacto de movimiento e hipoinsuflación, que limitan parcialmente la evaluación. Aorta torácica de calibre normal en todos sus segmentos, con algunas placas cálcicas en el arco. No se identifican imágenes sugerentes de flaps de disección ni hematomas intramurales. Arterial bronquial derecha que nace desde la aorta descendente, levemente dilatada, mide 2,5mm. Troncos vasculares supraaórticos elongados y de calibre conservado. Corazón de tamaño normal. No se aprecia derrame pleural ni pericárdico significativos. Vía aérea central principal permeable. Tubo traqueal a 10mm de la carina. Múltiples nódulos y algunas masas pulmonares bilaterales de distribución al azar, de contornos lobulados, centro hipodenso y con tendencia a confluir, los de mayor tamaño miden entre 45 y 50 mm en el LM y en ambos lóbulos inferiores. Enfisema centroacinar y paraseptal leve, con algunos quistes de aspecto enfisematoso. Adenopatías paratraqueales e hiliares derechas y subcarinales de hasta 15mm. Lesiones escleróticas en cuerpos vertebrales de T2, T3 y T7. Dilatación de venas periesofágicas. Vía venosa central derecha en vena innominada, en posición anómala.

Impresión diagnóstica:
Múltiples nódulos y masas pulmonares, de aspecto metastásico. Tubo traqueal en posición baja y vía venosa central derecha en posición anómala. Leve dilatación de una arteria bronquial. Adenopatías mediastínicas e hiliares, posiblemente secundarias. Lesiones escleróticas en cuerpos vertebrales de naturaleza indeterminada. Enfisema pulmonar leve. Ateromatosis aórtica. Várices periesofágicas.